TC DE TÓRAX
HALLAZGOS: Examen técnicamente adecuado, con buena opacificación de la arteria pulmonar y sus ramas. No se observan defectos de llene en el árbol arterial pulmonar compatibles con trombos. Tronco de la arteria pulmonar de 33 mm de diámetro. Cámaras cardiacas aumentadas de tamaño en forma global, con mayor compromiso auricular y con relación VD/VI < 1. Grandes vasos mediastínicos sin alteraciones. La aorta ascendente mide 29 mm. Adenopatías mediastínicas paratraqueales, subcarinales, subaórticas y paraaórticas, de hasta 13 mm. Otras adenopatías hiliares, mayor a derecha. Superficies pleurales y pericardio sin alteraciones. Árbol traqueo-bronquial principal permeable. Tubo endotraqueal a 31 mm de la carina. Imágenes de relleno alveolar que compromete ambos lóbulos inferiores y el lóbulo medio, asociado vidrio esmerilado difuso bilateral. Lesión de aspecto lítico no agresivo con gruesas trabéculas de predominio vertical a nivel del cuerpo vertebral de T10, compatible con un hemangioma.
IMPRESIÓN: Examen sin evidencias de tromboembolismo pulmonar. Focos de condensaciones bilaterales, según lo descrito. Cardiomegalia. Aumento del diámetro de la arteria pulmonar, que puede estar en contexto de hipertensión pulmonar. Adenopatías mediastínicas e hiliares.